INFORME DE TC DE TÓRAX
HALLAZGOS: Aorta torácica de calibre normal en todos sus segmentos, presenta un calibre máximo de 30 mm en su porción ascendente. No se identifican flaps de disección ni dilatación aneurismática. Aparente aumento difuso de la densidad parietal en aorta torácica y de troncos vasculares supraaórticos no cuantificable, no asociado a engrosamiento parietal significativo ni imágenes categóricas de hematomas intramurales. Leve cantidad de placas de ateroma parcialmente calcificadas en cayado y aorta descendente. Moderado derrame y leve engrosamiento pericárdico difuso, con espesor de hasta 4 mm, asociado a aumento de atenuación del tejido adiposo mediastínico anterior. Pequeña adenopatía pericardio frénica de 7 mm adyacente y en espacios prevascular y paratraqueales superiores e inferiores derechas de hasta 12 mm. Adenopatías cervicales bajas bilaterales de hasta 11 mm. Troncos supraaórticos de configuración habitual, permeables y de calibre conservado, sin flaps de disección. Placas ateromatosas mixtas, mayores en arteria subclavia izquierda. Tronco de la arteria pulmonar de calibre normal, mide 24 mm. Derrame pleural bilateral, con densidad líquida, moderado a izquierda y leve a derecha. Atelectasias subsegmentarias bibasales asociadas, mayores a izquierda. Corazón de tamaño normal. Pequeña calcificación en el plano valvular aórtico. Árbol traqueo-bronquial principal permeable. Divertículo traqueal posterolateral derecho prominente. No se identifican imágenes de condensación ni nódulos pulmonares sospechosos. Leve enfisema paraseptal en ambos lóbulos superiores. Discreto engrosamiento intersticial. Esqueleto torácico sin lesiones de aspecto destructivo ni infiltrativo evidentes
IMPRESIÓN DIAGNÓSTICA: Engrosamiento pericárdico asociado a moderado derrame, con aumento de atenuación del tejido adiposo adyacente, hallazgos que pudieran ser de origen inflamatorio infeccioso. Imprescindible correlacionar con antecedentes clínicos. Leve ateromatosis aórtica y de vasos supraaórticos, con aparente aumento difuso de la densidad parietal, hallazgo que si bien puede ser por contigüidad o de origen ateromatoso, se sugiere controlar para descartar proceso inflamatorio vascular. Derrame pleural bilateral, siendo moderado a izquierda. Algunos signos de congestión pulmonar.